Informe de TC de tórax

Hallazgos:
Tráquea y bronquios principales permeables, de calibre normal. Condensación subpleural y bandas atelectásicas en segmentos posteriores de ambos lóbulos inferiores. Derrame pleural leve bilateral. No se observan nódulos pulmonares mayores de 3 mm. Grandes vasos de trayecto normal. La aorta ascendente mide 29 mm y la descendente 24 mm. El tronco de la arteria pulmonar mide 26 mm. Engrosamiento concéntrico periaórtico asociado a aumento de densidad del tejido adiposo adyacente que compromete la aorta ascendente, pero no el espacio entre la aorta y la arteria pulmonar. Corazón de tamaño normal. Leve derrame pericárdico. Linfonodos mediastínicos levemente aumentados de tamaño. Linfonodos hiliares y parietales normales.

Impresión diagnóstica:
Derrame pleural bilateral. Derrame pericárdico. La imagen periaortica descrita plantea diagnostico diferencial entre inflamación de la pared aortica (aortitis), versus distensión y engrosamiento del receso pericardico periaortico. Leve condensación subpleural y bandas atelectásicas basales bilaterales